Informe de TC de tórax

Hallazgos:
Examen técnicamente adecuado, con buena opacificación de la arteria pulmonar y sus ramas. No se observan defectos de llene en el árbol arterial pulmonar compatibles con trombos. Tronco de la arteria pulmonar de 26 mm de diámetro. Cámaras cardiacas de tamaño conservado, con relación VD/VI < 1. Grandes vasos mediastínicos sin alteraciones. No se observan linfonodos mediastínicos aumentados de tamaño. Derrame pericárdico de leve cuantía. No se observa derrame pleural. Árbol traqueo-bronquial principal permeable. Focos de condensación y múltiples áreas en vidrio esmerilado en todos los segmentos pulmonares asociado a bandas parenquimatosas. Esqueleto torácico sin lesiones destructivas. Sonda enteral con extremo distal infradiafragmático. Catéter venoso central yugular derecho con extremo distal en la vena cava superior.

Impresión:
Examen sin evidencias de tromboembolismo pulmonar. Hallazgos descritos son altamente sugerentes de neumonía por COVID-19. Derrame pericárdico de leve cuantía.